Tomografía computada de tórax

Descripción de hallazgos:
Se logra adecuado contraste a nivel de arteria pulmonar y ramas segmentarias. Abundantes artefactos de movimiento limitan la visión de las ramas segmentarias y subsegmentarias. No se observan defectos de llene sugerentes de trombos. Tronco de la arteria pulmonar de calibre dentro de límites normales. Resto de grandes vasos mediastínicos de trayecto y calibre normal. Calcificaciones parietales aorticas y del tronco braquiocefalico. Cámaras cardiacas de tamaño normal, sin desviación de septo y con relación VD/VI menor a 1 Árbol tráqueo-bronquial principal permeable. Pulmones hipoinsuflados. Banda atelectásica en el segmento anterior del lobulo superior derecho. Condensación periférica de segmentos basales en forma bilateral, mayor a derecha. Bronquios segmentarios basales de lóbulos inferiores de paredes engrosadas y con tapones mucosos. Leve derrame pleural bilateral, mayor a derecha. No se observan linfonodos mediastínicos aumentados de tamaño. Bocio tiroideo intratoracico.

Impresión:
Examen negativo para tromboembolismo pulmonar. Leve derrame pleural bilateral. Atelectasias basales bilaterales. Bocio intratoracico.